TC de tórax
Hallazgos: Examen técnicamente adecuado, con buena opacificación de la arteria pulmonar y sus ramas principales. No se observan defectos de llene en el árbol arterial pulmonar compatibles con trombos. Tronco de la arteria pulmonar de 32 mm de diámetro. Cámaras cardiacas de tamaño conservado, con relación VD/VI < 1. Calcificaciones coronarias. Placas calcificadas aorticas y de ramas viscerales. Gran masa hiliar derecha sólida de aproximadamente 103 x 97 x 126 mm en sus diámetros transverso, anteroposterior y longitudinal respectivamente. Presenta algunas calcificaciones en su espesor. Invade el mediastino y hacia superior engloba el tronco braquiocefálico derecho, sin estenosarlo significativamente. Comprime la vena cava superior colapsándola.Colapsa en un segmento a la rama de la arteria pulmonar para el lobulo superior derecho. A nivel carinal, cruza la línea media englobando y estenosando parcialmente los bronquios principales derecho e izquierdo. Adenopatías prevasculares y subcarinales de hasta 26 mm. Adenopatías retrocrurales, en la cadena mamaria interna derecha y supraclaviculares bilaterales, formando un conglomerado a derecha de hasta 50 mm. Extenso derrame pleural derecho, con atelectasia casi completa del pulmón ipsilateral, permaneciendo escasamente insuflado el LSD. Pulmón izquierdo adecuadamente insuflados, sin imágenes de condensación ni nódulos sospechosos. Leve derrame pericárdico. Tráquea y bronquios principales permeables. Esqueleto torácico sin lesiones traumáticas ni infiltrativas evidentes. Adenopatías del hilio hepático y retroperitoneales.
Impresión diagnóstica: Examen sin evidencias de tromboembolismo pulmonar. Masa hiliar derecha de aspecto neoplásico, con compromiso regional según lo descrito. Adenopatías mediastínicas, retrocrurales, mamarias internas derechas y supraclaviculares. Severo derrame pleural derecho, con atelectasia casi completa del pulmón ipsilateral. Leve derrame pericárdico. Aumento de calibre de la arteria pulmonar, puede corresponder a hipertensión arterial pulmonar. Adenopatías del hilio hepático y retroperitoneales. Ateromatosis aorto-coronaria y de ramas viscerales.